TC de tórax

Descripción de hallazgos:
Árbol traqueo-bronquial principal permeable. No se identifica imágenes de condensación. Se mantiene de similares características el nódulo pulmonar del segmento apicoposterior del LSI (imagen 71). No han aparecido nuevos nódulos. Bandas atelectásicas en la língula. Superficies pleurales y pericardio sin alteraciones. Corazón de tamaño normal. Grandes vasos mediastínicos de trayecto y calibre normales. Disminución de tamaño de las adenopatías paraesofágicas inferiores derechas. La adenopatía para aórtica izquierda ha aumentado de tamaño, mide de 15 mm. Esqueleto torácico sin lesiones traumáticas ni infiltrativas evidentes. El esófago persiste con engrosamiento parietal concéntrico en su tercio distal, con extensión a la unión gastroesofágica y curvatura menor del estómago, actualmente presenta contenido hidroaéreo.

Impresión:
Aumento de tamaño de la adenopatía paraórtica. Disminución de tamaño de la adenopatía paresofágica. Resto sin cambios significativos.